Informe de TC de tórax

Descripción de hallazgos:
Vía aérea principal permeable. Pequeño traqueocele posterolateral derecho. Leve engrosamiento de las paredes bronquiales y tapones mucosos de predominio superior. Persisten de similar extensión y densidad las opacidades nodulares en vidrio esmerilado de predominio en lóbulos superiores así como los pequeños nódulos sólidos, sin cambios significativos. Tenue vidrio esmerilado residual en língula de similares características. No se han agregado nuevos focos de condensación ni nódulos. Superficies pleurales sin alteraciones. Corazón de tamaño normal. Calcificaciones coronarias y en plano valvular aórtico. Pericardio fino. Grandes vasos mediastínicos de trayecto y calibre normal. Ateromatosis aórtica y supraaórticos. Se ha retirado el catéter venoso central de inserción periférica izquierdo. Lesiones escleróticas en cuerpos vertebrales dorsales sin cambios. Bocio multinodular estable.

Impresión:
Estabilidad de los hallazgos inflamatorios-infecciosos respecto a estudio previo. Resto sin cambios significativos que consignar.